Informe de TC de tórax

Hallazgos:
Árbol traqueo-bronquial principal permeable. Enfisema centrolobulillar leve. Pulmones sin imágenes de condensación. Nódulo subsólido de 4mm en segmento apical del lóbulo superior derecho (imagen 105) y posterior del mismo lóbulo (imagen 167). Superficies pleurales y pericardio sin alteraciones. No hay presencia de neumotórax. Corazón de tamaño normal. Grandes vasos mediastínicos de trayecto y calibre normales. Placa ateromatosa calcificada en arteria subclavia izquierda. Ateromatosis calcificada de arco aórtico y aorta descendente. Ateromatosis coronaria izquierda. No se observan linfonodos mediastínicos aumentados de tamaño. Cambios degenerativos de columna dorsal. Disminución de altura anterior de la vértebra T12 asociada a colapso y esclerosis de plataforma superior , con aspecto de fractura flexo compresiva no reciente.

Impresión:
Sin evidencia de diseminación torácica. Pequeño nódulo pulmonar sub sólido, de naturaleza indeterminada. Ateromatosis aórtica y coronaria.